Informe de TC de tórax

Hallazgos:
Artefacto por movimiento respiratorio. Árbol tráqueo-bronquial principal permeable. Parénquima pulmonar sin evidencias de condensación. Pequeña opacidad triangular de 3 mm en el segmento anterior del lóbulo superior derecho, de aspecto no agresivo. No se observa derrame pleural. Corazón de tamaño normal. No se observa derrame pericárdico. Los vasos mediastínicos son de trayecto y calibre normal. Placas de ateroma parietales aórticas. No se observa linfonodos mediastínicos aumentados de tamaño. Esqueleto torácico sin evidencias de lesión ósea destructiva.

Impresión diagnóstica:
Examen sin evidencias de diseminación intratorácica de primario conocido.